Tomografía computada de tórax

Hallazgos:
Árbol traqueo-bronquial principal permeable. Pulmones adecuadamente insuflados. Han desaparecido los focos de condensación del lóbulo inferior derecho visibles en tomografia computada previa y han aparecido otros dos pequeños en el segmento superior y basal posterior de este lóbulo. Superficies pleurales y pericardio sin alteraciones. Corazón de tamaño normal. Grandes vasos mediastínicos de trayecto y calibre normales. No se observan linfonodos mediastínicos aumentados de tamaño. Adenopatías hiliares derechas de 9 mm en el eje menor sin cambios. Elementos de sutura metálicos en esternón. Esqueleto torácico sin lesiones.

Impresión:
Los hallazgos descritos en el lóbulo inferior derecho pueden corresponder a focos inflamatorios infecciosos. Adenopatías hiliares derechas estables.